Tomografía computada de tórax
Hallazgos: Árbol traqueobronquial principal permeable. Parénquima pulmonar sin imágenes de condensación. Los nódulos pulmonares descritos, no presentan cambios significativos de su morfología ni tamaño. Se ubican en los segmentos basales laterales de ambos lóbulos inferiores, a derecha mide 4 mm y a izquierda 3 mm (imagen 200 y 184 respectivamente). No han aparecido otros nódulos. Superficie pleural y pericardio sin alteraciones. Corazón de tamaño normal. Calcificaciones de arterias coronarias. Grandes vasos mediastínicos de trayecto y tamaño conservado. Linfonodos mediastínicos de tamaño conservado. No se observan lesiones óseas traumáticas ni destructivas. Cambios degenerativos de la columna dorsal. Ambos riñones de aspecto atrófico, disminuidos de tamaño, de contornos lobulados.
Impresión diagnóstica: Nódulos pulmonares estables en tamaño.